DESCRIPCIÓN DE HALLAZGOS:
Árbol traqueo- bronquial principal permeable. Ascenso del hemidiafragma izquierdo. No se observa imágenes de condensación. Persisten opacidades reticulares pulmonares bilaterales, de distribución periférica, mayor hacia las bases, asociado a bronquiolectasias por tracción, vidrio esmerilado y patrón de atenuación en mosaico bilateral, con áreas de atrapamiento aéreo bilaterales, sin variación significativa en cuanto a su extensión. No se observa panal. También persisten algunas densidades nodulares bilaterales menores de 5 mm. Nódulos calcificados bilaterales, benignos. Material de sutura en la periferia del pulmón derecho. No se observa derrame pleural. Corazón de tamaño normal. Dispositivo marcapaso en la región pectoral izquierda con electrodos en aurícula y ventrículo derechos. Aorta de trayecto y calibre normal. Ateromatosis cálcica en el arco aórtico y troncos supraaórticos. Tronco de la arteria pulmonar de calibre normal. No se observa linfonodos mediastínicos aumentados de tamaño. Esqueleto torácico sin lesiones destructivas. Clips metálicos en región mamaria izquierda.

IMPRESIÓN:
Enfermedad pulmonar intersticial fibrosa (neumonitis por hipersensibilidad crónica), sin cambios significativos. Ateromatosis aórtica.